Tomografía computada de tórax
Hallazgos: Árbol traqueo-bronquial principal permeable. Tubo traqueal en posición baja a 17 mm de la carina. Focos de condensación que comprometen el segmento posterior de lóbulo superior derecho, casi la totalidad de los lóbulos inferior y el segmento apicoposterior del lóbulo superior izquierdo. Otros pequeños focos de relleno alveolar en el lóbulo superior derecho. Aumento de la atenuación en vidrio esmerilado, asociado a engrosamiento septal liso hacia lóbulos superiores y lóbulo medio. Moderado derrame pleural izquierdo. Tubo de drenaje pleural basal derecho. No se observa derrame pericárdico. Corazón aumentado de tamaño expensas de las aurículas. Grandes vasos mediastínicos de trayecto y calibre normales. Ateromatosis cálcica en arco aórtico. Líneas venosas subclavia derecha y yugular izquierda con extremo distal en vena cava superior. Adenopatías mediastínicas infratiroidea izquierda, paratraqueales superiores e inferiores de hasta 12 mm. Adenopatía hiliar derecha de 10 mm. Esqueleto torácico sin lesiones traumáticas ni destructivas. Sonda enteral avanzada a estómago. Nódulo hipodenso del lóbulo tiroideo derecho de 26 mm.
Impresión: Focos de condensación bilaterales compatibles con neumonia. Moderado derrame pleural izquierdo. Signos de edema pulmonar. Adenopatías mediastínicas e hiliar derecha. Ateromatosis aórtica. Nódulo tiroideo derecho.